Tomografía computada de tórax

Hallazgos:
Tráquea y bronquios principales permeables, de calibre normal. En segmento basal posterior del lóbulo inferior izquierdo se observa quiste de paredes lisas y finas, que mide 16 mm. Bandas atelectásicas en lóbulo medio, língula superior y lóbulo inferior izquierdo. Trazas de enfisema centrolobulillar Pulmones adecuadamente insuflados. Sin condensación, nódulos, derrame pleural ni neumotórax. No se observa linfonodos mediastínicos mayores de 10 mm. Corazón de tamaño normal. Sin derrame pericárdico. Grandes vasos mediastínicos de trayecto. Arteria pulmonar levemente dilatada, mide 28 mm. Ateromatosis parcialmente calcificada en aorta, vasos supraaórticos y coronarios. Algunas placas de ateroma en la cayado aórtico y aorta descendente son gruesas y tienen contorno irregular. Esqueleto torácico sin lesiones infiltrativas. Dilatación esofágica, mide de hasta 26 mm

Impresión:
Estudio sin evidencia de diseminación de primario conocido. Ateromatosis aortocoronaria.